Tomografía computada de tórax
Hallazgos: Imágenes densas en la porción declive traqueal, que pueden corresponder a secreciones. Árbol traqueo-bronquial principal permeable. Elevación del hemidiafragma derecho. Foco de condensación del segmento basal anterior del lóbulo inferior derecho, y del lóbulo medio. Atelectasia subsegmentarias en el segmento basal anteromedial del lóbulo inferior izquierdo. Pequeño foco en vidrio esmerilado en la periferia del segmento anterior del lóbulo superior derecho. Mínimo derrame pleural a derecha y leve a izquierda. Superficie pericárdica sin alteraciones. Corazón de tamaño normal. Grandes vasos mediastínicos de trayecto y calibre normales. No se observan linfonodos mediastínicos aumentados de tamaño. Esqueleto torácico sin lesiones traumáticas ni infiltrativas evidentes.
Impresión: Focos de condensación en lóbulo medio e inferior derecho.. Atelectasias subsegmentarias bibasales. Derrame pleural bilateral, mínimo a derecha y leve a izquierda.